TC de tórax
Hallazgos: Tráquea y bronquios principales permeables. Engrosamiento bronquial del bronquio lobar inferior izquierdo y todas sus ramas, asociado impactaciones mucosas periféricas. Árbol en brote bilaterales de predominio en segmentos basales derechos. Focos de condensación con cavitaciones en el segmento posterior del lóbulo superior derecho, segmento superior del lóbulo inferior izquierdo y ápicoposterior del lóbulo superior izquierdo. Focos de vidrio esmerilado bilaterales en segmento apical y posterior del lóbulo superior derecho y apicoposterior del lóbulo superior izquierdo. Bandas atelectásicas subsegmentarias en língula y lóbulo medio. Superficies pleurales y pericardio sin alteraciones. Corazón de tamaño normal. Grandes vasos mediastínicos de trayecto y calibre normales. No se observan linfonodos mediastínicos mayores de 10 mm en eje menor. Esqueleto torácico sin lesiones traumáticas ni agresivas.
Impresión diagnóstica: Bronquiolitis respiratoria asociado a focos de condensación cavitados y áreas de vidrio esmerilado, de aspecto inflamatorio - Infeccioso. Considerar TBC.